TC DE TÓRAX
HALLAZGOS: Árbol traqueo-bronquial principal permeable. No se observan focos de condensación ni nódulos sospechosos. Superficies pleurales y pericardio sin alteraciones. Corazón de tamaño normal. Grandes vasos mediastínicos de calibre y trayecto conservados. Timo en mediastino anterior. No se observan linfonodos mediastínicos mayores de 10 mm. Esqueleto torácico sin lesiones traumáticas ni destructivas evidentes.
IMPRESIÓN DIAGNÓSTICA: Examen sin hallazgos patológicos.